TC de tórax

Descripción de hallazgos:
Pequeño nódulo de 2 mm en segmento apical del lóbulo superior derecho. Nódulo de 3 mm en el segmento medial del lóbulo medio y opacidad nodular de 4 mm en el segmento lateral. En el lóbulo inferior se visualizan cuatro opacidades nodulares que ocupan los segmento anterior lateral, la mayor de ellas de 5 mm. Nódulo de 4 mm en el segmento posterior del lóbulo inferior izquierdo. Nódulo de 4 mm en este mismo segmento. Dos pequeños nódulos en el lóbulo superior izquierdo de 4 y 3 mm, algo más superior. No se observan focos de condensación ni derrame pleural. Grandes vasos de configuración y calibre conservado. Corazón de tamaño normal. No se observa linfonodos hiliares o mediastínicos aumentados de tamaño. Esófago prominente con contenido aéreo y líquido en su interior. Colelitiasis

Impresión:
Pequeños nódulos y opacidades nodulares bilaterales de naturaleza indeterminada, no mayores de 5 mm, que se suigere controlar. Colelitiasis.